Hallazgos:
Tráquea y bronquios principales permeables. Pulmones de volumen y arquitectura normal, pequeños nódulos descritos en estudio previo permanecen sin variación, no se ha agregado nuevos nódulos pulmonares. En el mediastino no se observa adenopatías, el corazón y los grandes vasos son de calibre y trayecto normal, hay calcificación coronaria escasa. No hay derrame pleural ni pericárdico. Reservorio de quimioterapia en pared torácica superior izquierda, con extremo de catéter en vena cava superior.

Impresión:
Sin variación significativa respecto a estudio previo.